Tomografía computada de tórax

Hallazgos:
Artefacto por movimiento respiratorio, que disminuye la calidad de imagen. Vía aérea principal permeable, traqueostomía bien situada, secreciones en la tráquea proximal a la traqueostomía y en el lumen de los bronquios principales. Leve aumento de tamaño de las condensaciones periféricas del lóbulo inferior derecho y aparición de pequeños focos de condensación peribroncovasculares periféricos en los segmentos basales posterior y lateral de ambos lóbulos inferiores. Neumotórax laminar izquierdo. No se observa derrame pleural. Ha disminuido el neumomediastino. Corazón y vasos del mediastino sin cambios. Sonda enteral avanzada a abdomen. Se ha retirado el catéter central periférico derecho. Catéter central periférico izquierdo con extremo distal en esta en vena innominada. Resto del examen sin nuevos hallazgos que consignar.

Impresión:
Aparición en el pequeñas condensaciones periféricas en lóbulos inferiores. Disminución del neumomediastino. Resto sin cambios.